TC DE TÓRAX
DESCRIPCIÓN DE HALLAZGOS: Sutura metálica de esternotomía media una de ellas con una fractura posterior, en la tercera asa, sin desplazamiento. Corazón de tamaño normal. Clips quirúrgicos de By-pass coronario. Tráquea y bronquios principales permeables. Aorta de calibre conservado con algunas placas de ateromatosis cálcica. Calcificaciones de arterias coronarias. Tronco de la arteria pulmonar de calibre conservado. Parénquima pulmonar de densidad tomográfica conservada. No se observa nódulos ni condensaciones. No se observa derrame pleural ni neumotórax. Nódulo con densidad adiposa en la glándula suprarrenal derecha de 1.0 cm. con aspecto de un mielolipoma. Hernia de Bochdalek bilateral con contenido adiposo. Lesiones focales renales bilaterales que pueden corresponder a quistes, lo que podría ser evaluado con ecotomografia.
IMPRESIÓN DIAGNÓSTICA: Ateromatosis aórtica y de arterias coronarias. Pequeño mielolipoma suprarrenal derecho.